Informe de TC de tórax

Descripción de hallazgos:
Vía aérea principal permeable. Extenso vidrio esmerilado peribroncovascular y periférico en todos los lóbulos pulmonares, predomina en la periferia, se acompaña de pequeños focos de condensación peribroncovasculares en los lóbulos superiores e inferiores, en el lóbulo inferior izquierdo asociados a leve dilatación bronquial y algunos signos de disminución de volumen. No se observa derrame pleural. Grandes vasos mediastínicos de calibre normal. Calcificaciones parietales aórticas y en troncos supraaórticos. Corazón de tamaño normal, calcificaciones en arterias coronarias. No se observa derrame pericárdico. No se observaron adenopatías. No se observan lesiones óseas de carácter agresivo. Contenido hiperdenso y calcificado en el lumen vesicular.

Impresión:
Neumonía multifocal extensa, con patrón altamente sugerente de Covid 19, con algunos signos de organización. Ateromatosis aortocoronaria. Colelitiasis.